Tomografía computada de tórax
Antecedentes: Sepsis de foco indeterminado.
Descripción de hallazgos: Atelectasias posteriores bilaterales y leve condensación subpleural posterior bilateral, sin otros hallazgos asociados. No se observan nódulos centrolobulillares ni signos inflamatorios bronquiales. Escasas imágenes de vidrio esmerilado en el lóbulo superior derecho hacia posterior. Superficies pleurales normales, sin derrame. Aorta torácica y arteria pulmonar de calibre conservado. Aterosclerosis aórtica y coronaria. Corazón de tamaño normal. Válvulas cardíacas sin alteraciones evidentes. Pericardio sin alteraciones. No se observan adenopatías hiliares o mediastínicas. Linfonodos cervicales inferiores axilares normales. Suturas metálicas esternales.
Impresión: Atelectasias posteriores bilaterales.